TOMOGRAFÍA COMPUTADA DE TÓRAX

HALLAZGOS:
Tráquea y bronquios principales permeables. Existe un leve aumento de las imágenes reticulares periféricas bilaterales de predominio basal y posterior ya vistas en examen previo, con escasas bronquiolectasias como signo de fibrosis. No se observan imágenes de condensación ni nódulos sospechosos. No se observa derrame pleural. No se observa linfonodos mediastínicos mayores de 10 mm. Corazón de tamaño normal. Grandes vasos mediastínicos de trayecto y calibre conservado.

IMPRESIÓN DIAGNÓSTICA:
Signos de enfermedad pulmonar difusa con elementos de fibrosis de leve mayor cuantía que en examen previo.